TC de tórax
Hallazgos: El tronco de la arteria pulmonar se ve dilatado hasta 42 mm, ambas ramas principales intrapulmonares se ven permeables. Venas pulmonares drenan hacia la aurícula izquierda, se observan permeables. Corazón aumentado de tamaño a expensas de cavidades derechas, con hipertrofia de la pared del ventrículo derecho. Aorta torácica presenta calibre conservado, no hay hipertrofia de las arterias bronquiales. Moderado derrame pericárdico, sin evidente realce de las hojas pericárdicas. Tráquea y bronquios principales permeables. Pulmones insuflados, con patrón de atenuación en mosaico y áreas de aumento en vidrio esmerilado. Algunas bandas atelectásicas en la língula y el lóbulo medio. Adenopatías mediastínicas paratraqueales altas, bajas, en la región subcarinal y prevascular. Incidentalmente, se ve aumento difuso del tamaño de la tiroides.
Impresión diagnóstica: Signos de hipertensión pulmonar y sobrecarga del ventrículo derecho. Moderado derrame pericárdico. Adenopatías mediastínicas. Atenuación en mosaico del parénquima pulmonar, más probablemente en contexto de hipertensión pulmonar. Bocio.